TC DE TÓRAX
ANTECEDENTES: Compromiso de conciencia estudio. Obs sepsis foco no precisado.
HALLAZGOS: Gran masa hiliar y mediastínica derecha, con densidad partes blandas, de 65 x 64 x 91, de centro hipodenso, que impresiona corresponder a un conglomerado de adenopatías, que invade la pared del atrio izquierdo, la vena pulmonar superior derecha, el bronquio intermedio, comprime la vena cava superior, que tiene lumen filiforme y envuelve la vena pulmonar inferior derecha, el bronquio para el LSD y la arteria pulmonar ipsilateral. Cruza la línea media infiltrando el segmento proximal del bronquio fuente izquierdo y contactando el esófago. Tráquea permeable. Engrosamiento difuso de las paredes bronquiales. Ocupación por contenido hipodenso del bronquio lobar inferior derecho y de bronquios segmentarios. Masa cavitada de 38 mm en el segmento medial del lóbulo medio, de bordes internos irregulares y pared engrosada de hasta 10 mm, contacta la superficie pleural. Nódulos centrolobulillares en el lóbulo medio. Focos de relleno alveolar en los segmentos basales del LID. Leve enfisema centrolobulillar y paraseptal. Derrame pleural laminar derecho. Corazón aumentado de tamaño por dilatación del VI. Calcificaciones coronarias. Adenopatías mediastínicas prevascular derecha, paratraqueales bilaterales superiores e inferiores y del ligamento pulmonar izquierdo de hasta 16 mm, de centro hipodenso. Adenopatías axilares izquierdas de hasta 24 mm. Aorta torácica y sus ramas principales de trayecto y calibre normal, con placas ateroma parcialmente calcificadas parietales. Tronco de la arteria pulmonar de calibre normal. Dilatación de arterias bronquiales hacia el hilio pulmonar derecho desde el arco aórtico distal. Acuñamiento de los cuerpos vertebrales T6 y T10. Nódulo tiroideo hipodenso en lóbulo derecho de 9 mm.
IMPRESIÓN: Masa hiliar derecha con extensión al mediastino de aspecto neoplásico, con las características descritas. Adenopatías mediastínicas bilaterales y axilares izquierdas. Masa cavitada en lóbulo medio, que podría corresponder a neoplasia, parece menos probable origen inflamatorio. Focos de relleno alveolar basales derechos con signos de obstrucción bronquial y nódulos centrolobulillares en el lóbulo medio, considerar aspiración. Leve enfisema pulmonar. Dilatación ventricular izquierda. Ateromatosis cálcica aortocoronaria. Dilatación de arterias bronquiales. Acuñamientos vertebrales dorsales. Nódulo tiroideo derecho.